Tomografía computada de tórax

Hallazgos:
Marcapasos en región pectoral izquierda, con electrodos en orejuela y ventrículo derecho Adecuada opacificación de arterias pulmonares. No se identifican defectos intraluminales sugerentes de tromboembolismo pulmonar. Árbol tráqueo-bronquial principal permeable. Pulmones bien insuflados, sin sombras de condensación ni nódulos. No se observa derrame pleural. No se observa linfonodos mediastínicos aumentados de tamaño. Grandes vasos mediastínicos de trayecto y calibre normal. Tronco de arteria pulmonar dentro de limites normales Corazón de tamaño normal, con adecuada relación entre sus cámaras. Se observa un nódulo con calcificaciones en su periferia en relación a lóbulo tiroídeo izquierdo.

Impresión diagnóstica:
Examen sin hallazgos sugerentes de TEP Nódulo tiroídeo. Se sugiere estudio con ecografía tiroódea.